Informe de TC de tórax

Hallazgos:
Tráquea y bronquios principales permeables. Ascenso del hemidiafragma izquierdo, que desplaza al corazón hacia superior y derecha y determina atelectasias basales izquierdas, de similares características en estudio previo. En el espesor del parénquima pulmonar, se observa un nódulo calcificado de aspecto benigno en el segmento posterior del lóbulo superior derecho, sin cambios. (Imagen 143). No se observa foco de condensación, derrame pleura ni otros nódulos pulmonares. Pericardio sin alteraciones. Corazón de tamaño normal. Grandes vasos mediastínicos permeables y de calibre conservado. Ateromatosis parcialmente calcificada de las coronarias, aorta y vasos supraaórticos. No se identifican linfonodos mayores de 10 mm. No se observan lesiones óseas traumáticas ni destructivas. Cambios postquirúrgicos de tiroidectomía. Quiste hepático simple izquierdo de 9 mm

Impresión diagnóstica:
Examen sin hallazgos sugerentes de diseminación torácica. Ascenso de hemidiafragma izquierdo, sin cambios. Ateromatosis aortocoronaria.